Hallazgos: Tráquea y bronquios fuentes permeables. Masa sólida central de 35 x 29 mm, a nivel de la carina de los bronquios segmentarios basales izquierdos que amputa un bronquio subsegmentario basal anteromedial y contacta ampliamente con la pleural mediastínica (previamente medía 33 x 25 mm). Los numerosos nódulos sólidos en ambos campos pulmonares han aumentado en número y tamaño, a mode de ejemplo, un nódulo del segmento basal lateral del LID que medía 4 mm mide 10 mm y un nódulo paracisural derecho de 3 mm mide 5 mm y se encuentra cavitado. Cambios cicatriciales apicales izquierdos y enfisema pulmonar. No se observa derrame pleural. Corazón de tamaño normal. Calcificaciones coronarias y en troncos supraaórticos. Estabilidad de las adenopatías subcarinales confluentes, de 18 mm en el eje menor. Ha disminuido de tamaño la adenopatía paratraqueal inferior izquierda adyacente al esófago, mide en el examen previo 15 mm y actualmente 12 mm. Aorta con calcificaciones en su pared, con placas ateromatosasa mixtas, algunas ulceradas y aumento de calibre de la porción ascendente de 40 mm de diámetro. Hernia hiatal por deslizamiento, con fondo gástrico ascendido al tórax. Fracturas costales anteriores derechas de aspecto no reciente.
Impresión: Levemente aumento de tamaño la masa pulmonar izquierda. Adenopatías mediastínicas, las subcarinales estables en tamaño y la paratraqueal inferior izquierda de menor tamaño. Nódulos pulmonares bilaterales de mayor número y tamaño. Dilatación de aorta ascendente. Hernia hiatal. Ateromatosis aortocoronaria y de troncos supraaórticos.